Tomografía computada de tórax
Hallazgos: Árbol traqueo bronquial principal permeable. Nódulo de 3.4 mm en el segmento apicoposterior del lóbulo superior izquierdo. Nódulo de contornos irregulares en el segmento superior del lóbulo inferior izquierdo de 9.4 mm de diámetro. Nódulo poligonal de 7 mm de diámetro en el segmento ápico posterior del lóbulo superior izquierdo, asociado a algunas bandas parenquimatosas densas de aspecto residual. Nódulo de 2.3 mm de diámetro en el segmento anterior del lóbulo superior izquierdo. Nódulo de 2.5 mm de diámetro en el segmento superior del lóbulo inferior izquierdo, por su aspecto impresiona corresponder a impactación mucosa de vía aérea pequeña. Nódulo de 2.5 mm de diámetro en el segmento basal anterior del lóbulo inferior derecho. Imágenes lineales de aspecto residual en el segmento anterior del lóbulo superior derecho, que provocan discreta distorsión de la arquitectura pulmonar y se asocian a algunas bronquiectasias. También se observan imágenes lineales de aspecto residual en el segmento basal posterior del lóbulo izquierdo, con pequeñas bronquiectasias asociadas. Abundantes placas calcificadas en las paredes aórticas y sus ramas. Cámaras cardíacas discretamente aumentadas de tamaño. Calcificaciones en arteria coronaria izquierda.
Impresión: Pequeños nódulos pulmonares de naturaleza indeterminada. Nódulo poligonal de aspecto cicatricial en el lóbulo superior izquierdo. Nódulo de contornos espiculados en el segmento superior del lóbulo inferior izquierdo, que puede corresponder a lesión maligna. Ateromatosis cálcica aórtica y coronaria.